Informe de TC de tórax
Descripción de hallazgos: Vía aérea principal permeable. Algunas impactaciones mucosas en bronquios subsegmentarios del lóbulo medio, asociado a leve engrosamiento de la vía aérea periférica. Opacidades nodulares centrolobulillares y peribronquiales en el lóbulo medio y en el segmento apicoposterior del lóbulo superior izquierdo. Atelectasias posteriores bilaterales asociado leve derrame pleural sin signos de loculación No se observan nódulos pulmonares mayores de 5 mm. Bandas atelectasias subsegmentarias en lóbulo medio y LII. Leve derrame pleural izquierdo. Grandes vasos de trayecto y calibre conservados. Corazón de tamaño normal. Leve derrame pericárdico. No se observan adenopatías mediastínicas. Algunos cambios degenerativos de la columna dorso-lumbar baja. Sin lesiones óseas de aspecto agresivo. Bazo aumentado de tamaño, mide de 141 mm en su eje mayor.
Impresión: Nódulos centrolobulillares en lóbulo medio y LSI que impresionan de etiología inflamatoria. Atelectasias bibasales y leve derrame pleural. Leve derrame pericárdico. Esplenomegalia.